TC de tórax
Hallazgos: Árbol traqueo bronquial principal permeable. Grandes vasos mediastínicos de trayecto y calibre normal. Arterio esclerosis de arterias coronarias especialmente la arteria descendente anterior. Pulmones adecuadamente insuflados, sin imágenes de condensación. Persiste pequeña banda atelectásica a nivel de la língula. Nódulos pulmonares de 5 mm en el segmento superior y en el segmento lateral del lóbulo inferior derecho y en el segmento superior del lóbulo inferior izquierdo, sin cambios respecto a examen previo. No se observan linfonodos mediastínicos aumentados de tamaño. No se observa derrame pleural ni neumotórax. Corazón de tamaño normal. No se observa derrame pericárdico. Espondilosis dorsal.
Impresión: Nódulos pulmonares de naturaleza indeterminada, sin cambios respecto a examen previo. Ateromatosis cálcica coronaria.